Hallazgos: Aorta torácica de calibre normal, no presenta cambios inflamatorios, aneurismas ni estenosis luminales. Troncos supraaórticos con secuencia de origen convencional, son de calibre normal, inclusive la arteria subclavia derecha sólo muestra estenosis leve distal. Arteria pulmonar de calibre normal, permeable, sin alteraciones parietales. Corazón de tamaño normal. Superficies pleurales y pericardio sin alteraciones. Pulmones adecuadamente insuflados, sin opacidad patológicas. Vena cava superior e inferior permeables. Vena pulmonares sin alteraciones.
Impresión diagnóstica: Sin evidencia de cambios inflamatorios vasculares intratorácicos. Leve estenosis subclavia distal derecha sin variación.